Informe de TC de tórax

Hallazgos:
Árbol traqueo-bronquial principal permeable. No se observa foco de condensación. Algunos nódulos subpleurales y centrolobulillares en el segmento basal posterior del lóbulo inferior derecho. Extenso retículo subpleural bilateral, con áreas de panalización y bronquiectasias y bronquiolectasias por tracción, sin un claro gradiente ápico-basal. Leve engrosamiento septal interlobulillar liso bilateral No se identifica derrame pleural ni neumotórax. Corazón de tamaño normal. Algunas calcificaciones de vaso coronario. Grandes vasos mediastínicos de trayecto y calibre normales. El tronco arteria pulmonar mide 29 mm a nivel tronco, en el límite normal alto. Ateromatosis cálcica aórtica. Adenopatías paratraqueal inferior derecha y subcarinal hasta 14 mm. No se observan lesiones óseas de aspecto agresivo. Cambios degenerativos de la columna dorsal. Fracturas antiguas de los arcos posteriores de la décima y undécima costillas izquierdas y de la novena costilla izquierda.

Impresión:
Pequeños nódulos pulmonares en el lóbulo inferior derecho, de probable origen inflamatorio - Infeccioso. Signos de enfermedad intersticial difusa fibrosante, con patrón UIP. Ateromatosis cálcica aortocoronaria. Adenopatías paratraqueal inferior derecha y subcarinal, inespecíficas. Cambio degenerativo de la columna dorsal. Fracturas antiguas de arcos costales posteriores bilaterales.